Hallazgos: Árbol traqueo-bronquial principal permeable. Pulmones adecuadamente insuflados, sin imágenes de condensación. Tenues opacidades lineales y reticulares de predominio en lóbulos superiores. Atelectasias lineales en lóbulos superior e inferior izquierdo. Corazón de tamaño normal. Calcificación leve de arterias coronarias. Grandes vasos mediastínicos de trayecto y calibre normales. No se observan linfonodos mediastínicos aumentados de tamaño. Esqueleto torácico sin lesiones traumáticas ni infiltrativas evidentes.
Impresión: Discreta alteración pulmonar intersticial, compatible con bronquiolitis respiratoria con fibrosis, entidad vinculada al hábito tabáquico. Leve calcificación coronaria.